TC de tórax
Hallazgos: Examen técnicamente adecuado, con buena opacificación de la aorta, arteria pulmonar y sus ramas. No se observan defectos de llene en el árbol arterial pulmonar compatibles con trombos. Tronco de la arteria pulmonar de 26 mm de diámetro. Cámaras cardiacas de tamaño conservado, con relación VD/VI < 1. Calcificaciones en válvula aórtica. Aorta torácica de calibre y trayecto conservados en todos sus segmentos. Sin signos sugerentes de disección, hematoma intramural o ulcera penetrante. Resto de los grandes vasos mediastínicos sin alteraciones. No se observan linfonodos mediastínicos aumentados de tamaño. No se observa derrame pleural. Pericardio sin alteraciones. Árbol traqueo-bronquial principal permeable. Pulmones adecuadamente insuflados, sin imágenes de condensación ni nódulos pulmonares mayores 5 mm de diámetro. Quiste pulmonar de 5 mm de diámetro en el segmento basal medial del lóbulo inferior derecho, sin cambios respecto previo Leve retículo subpleural bilateral en ambas bases pulmonares, que impresiona de menor cuantía en estudio previo. Esqueleto torácico con pequeña esclerótica 9 mm de diámetro en el cuerpo vertebral de T9, sin cambio. Dos lesiones redondeadas líticas, no agresivas, en el cuerpo vertebral de T8 y T7, sin cambios respecto previo. No se identifican otras lesiones traumáticas ni destructivas.
Impresión: Examen sin signos sugerentes de síndrome aórtico ni tromboembolismo pulmonar. Calcificación en la válvula aórtica. Lesión esclerótica en el cuerpo vertebral de T9, sugerente a foco de enostosis.